Informe de TC de tórax

Hallazgos:
No se observan defectos de llene de contraste en arteria pulmonar ni en sus ramas. La relación VD/VI es normal, menor a 1. El tronco de la arteria pulmonar tiene un calibre normal de 18 mm. Grandes vasos mediastínicos de calibre y trayectos normales. Defecto lineal en la arteria subclavia izquiwerda proximal previo a emergencia de la vertebral, que produce estenosis aparentemente significativa. Superficies pleurales y pericárdica sin alteraciones. No se observan linfonodos mediastínicos mayores a 10 mm. Vía aérea principal permeable. Algunas opacidades nodulares en la periferia del LSD, la mayor de 5 mm. Escasas bronquiectasias cilíndricas, predominantes a nivel lingular, e imágenes de impactación mucosa de vía aérea periférica, en língula, lobulo medio y lobulo superior derecho. Pequeña imagen en vidrio esmerilado periférica de 8 mm. (img.129) No se observa derrame pleural Esqueleto óseo sin lesiones destructivas.

Impresión:
Examen sin evidencias de tromboembolía pulmonar. Patología de la vía aérea caracterizada por bronquiectasias cilíndricas e impactación mucosa de via aérea pequeña. Pequeños nódulos de naturaleza indeterminada en el lobulo superior derecho. Defecto luminal de la arteria subclavia izquierda proximal que puede corresponder a disección localizada o accidente de placa ateromatosa, se sugiere caracterizar flujo con doppler arterial subclavio-vertebral dirigido.